TC de tórax
Hallazgos: Árbol tráqueo-bronquial principal permeable. Pulmones bien insuflados, sin imágenes de condensación. Atelectasias bilaterales subsegmentarias. Arteria subclavia derecha aberrante. Aumento del diámetro de la arteria pulmonar, a nivel del tronco mide 36mm Adenopatías hiliares izquierdas hipervasculares, de hasta 24mm, sin cambios significativos. Nódulo sólido central de 21mm en el LII. Nódulo profundo en la pared torácica izquierda. Nódulos periféricos en el LII sin cambios. No se observa derrame pleural ni pericárdico. No se observa linfonodos mediastínicos aumentados de tamaño. Corazón de tamaño normal.
Impresión diagnóstica: Lesiones hipervasculares en hilio izquierdo, nódulos sólidos en LII y nódulo de pared torácica izquierda, sin cambios significativos. Atelectasias bilaterales subsegmentarias. Aumento del diámetro de la arteria pulmonar, podría traducir hipertensión pulmonar.